INFORME DE TC DE TÓRAX

HALLAZGOS:
Árbol tráqueo-bronquial principal permeable. Grandes vasos mediastínicos de trayecto y calibre normal. Tronco de arteria pulmonar mide 31 mm. Pulmones bien insuflados, sin imágenes de condensación. Bandas atelectasicas en ambos lóbulos inferiores. Nódulos de 2 mm en el segmento superior del LID, sin cambios. No se observa derrame pleural. No se observa linfonodos mediastínicos aumentados de tamaño. Corazón de tamaño normal. Aplastamientos de cuerpos vertebrales dorsales.

IMPRESIÓN DIAGNÓSTICA:
Nódulo pulmonar, de naturaleza indeterminada, sin cambios significativos respecto a examen previo. Bandas atelectásicas bibasales, sin cambios respecto a exámenes previos.